Hallazgos:
Examen técnicamente adecuado, con buena opacificación de la arteria pulmonar y sus ramas. Defectos de llene en ramas arteriales pulmonares segmentarias para el segmento lingular, apico posterior y anterior del lóbulo superior izquierdo, y del segmento anterior del lóbulo superior derecho, basal posterior y superior del lóbulo inferior derecho compatibles con trombos. Tronco de la arteria pulmonar de 29 mm de diámetro. Cámaras cardiacas de tamaño conservado, con relación VD/VI < 1. Grandes vasos mediastínicos sin alteraciones. No se observan linfonodos mediastínicos aumentados de tamaño. Superficies pleurales y pericardio sin alteraciones. Árbol traqueo-bronquial principal permeable. Nódulo sólido de bordes espiculados en el segmento apico posterior izquierdo, de 9 mm. Bandas atelectásicas subsegmentarias basales derecha. Esqueleto torácico sin lesiones. En cortes abdominales se observa una lesión focal en el lóbulo hepático derecho, hipodensa, de bordes irregulares y aproximadamente 35 mm.

Impresión diagnóstica:
Tromboembolismo pulmonar segmentario y subsegmentario bilateral de aspecto agudo, sin signos de sobrecarga ventricular. Nódulo pulmonar sólido especulado, sospechoso de malignidad. Considerar implante secundario. Atelectasias subsegmentarias basales derechas. Lesión focal hepática. Se sugiere estudio con TC de abdomen y pelvis con contraste con fase tardía.